Tomografía computada de tórax
Hallazgos: Árbol tráqueo-bronquial principal permeable. Pulmon izquierdo considerablemente disminuido de volumen. Focos de condensación en el lóbulo inferior izquierdo. Neumotórax izquierdo de escasa cuantía. Drenaje pleural izquierdo apical intracisural. Drenaje pleural izquierdo basal bien posicionado. Aumento de grosor de la pleura visceral del pulmón izquierdo. Pequeña opacidades focales en el segmento posterior de lóbulo superior derecho Grandes vasos mediastínicos de trayecto y calibre normal. Algunas adenopatias mediastínicos periaorticas. (2) Corazón de tamaño normal.